Descripción de hallazgos: Árbol traqueo-bronquial principal permeable. Se identifica un gran foco de condensación asociado a atelectasia de gran parte del lóbulo inferior izquierdo asociado a derrame pleural moderado, Algunas opacidades de relleno alveolar en el lóbulo medio e inferior derecho, asociado a atelectasias. Pericardio sin alteraciones. Corazón de tamaño normal. Grandes vasos mediastínicos de trayecto y calibre normales. No se observan linfonodos mediastínicos aumentados de tamaño. Esqueleto torácico sin lesiones.
Impresión: Múltiples focos de condensación bilaterales, asociados a atelectasias, con mayor compromiso del lóbulo inferior izquierdo. Derrame pleural izquierdo.